TC de tórax

Hallazgos:
Se obtuvo representación adecuada del tronco de las ramas de la arteria pulmonar, no se demostró defectos de llene, ramas ocluidas ni estenóticas. El calibre de la arteria pulmonar es de 25 mm. Corazón de tamaño normal. No hay derrame pleural ni pericárdico. Las arterias bronquiales son visibles, pero impresionan de calibre normal. Aorta torácica de calibre conservado. En el mediastino antero superior, lateralizado a izquierda, persiste una lesión nodular alargada, que no ha variado significativamente respecto a tomografía previa de año 2011. Tráquea y bronquios principales permeables. Pulmones bien expandidos, sin evidencias de enfermedad intersticial, fenómenos hipoventilatorios en la región posterior de las bases pulmonares que se revirtieron en la adquisición en prono.

Impresión:
Sin evidencias de tromboembolismo pulmonar agudo o crónico. No observo otro compromiso pulmonar intersticial.